Informe de TC de tórax
Hallazgos: Árbol traqueobronquial principal permeable. Engrosamiento difuso de la pared de la tráquea. No se observa focos de condensación. Retículo periférico, de predominio hacia la porción posterior de ambos lóbulos inferiores, que en su mayoría desaparece en prono, correspondientes a hipoinsuflación. Nódulo sólido de 6 mm en el segmento anterior de LSI (imagen 39 supino, 17 prono), de leve mayor tamaño que en examen anterior (previo 4 mm). Atelectasias subsegmentarias en LM y bibasales. Ascenso diafragmático derecho. Superficies pleurales y pericardio sin alteraciones. Aumento de calibre del tronco de la arteria pulmonar hasta 33 mm, sin cambios. Aorta de calibre y trayecto normales, permeable. Ateromatosis cálcica aórtica leve. Corazón de tamaño normal. Algunas calcificaciones coronarias sin cambios. No se observan linfonodos mediastínicos aumentados de tamaño. Esqueleto torácico sin lesiones traumáticas ni destructivas. Reservorio subcutáneo pectoral derecho con catéter con extremo distal en vena cava superior.
Impresión: Nódulo en el LSI, de leve mayor tamaño que en examen previo. Aumento de calibre del tronco de la arteria pulmonar. Ateromatosis aorto-coronaria.